DESCRIPCIÓN DE HALLAZGOS: Árbol tráqueo-bronquial principal permeable. Pequeña burbuja aérea paratraqueal derecha de hasta 7 mm. Grandes vasos mediastínicos de trayecto y calibre normal. Pulmones bien insuflados, sin imágenes de condensación ni nódulos. Opacidades en bandas de aspecto atelectásico bibasales No se observa derrame pleural. No se observa linfonodos mediastínicos aumentados de tamaño. Corazón de tamaño normal. En ventana ósea no se observan lesiones traumáticas. La sexta costilla izquierda impresiona hipoplásica e impronta levemente el parénquima pulmonar.
IMPRESIÓN: Examen sin hallazgos patológicos significativos.